TC de tórax

Descripción de hallazgos:
Acentuado artefacto por movimiento respiratorio, que disminuye la calidad de imagen. Árbol traqueobronquial con secreciones en tráquea y bronquios segmentarios del lóbulo inferior izquierdo. Foco de condensación y atelectasias en lóbulo inferior izquierdo, otro foco de condensación peribroncovascular en el segmento posterior del lóbulo superior derecho. No se observa derrame pleural ni pericárdico. Atelectasias subsegmentarias en lóbulo inferior derecho Dilatación de aorta ascendente, mide 47 mm. Dilatación del tronco de la arteria pulmonar, mide 41 mm. Ateromatosis aórtica y coronaria. Corazón de tamaño aumentado, a expensas de cavidades derechas. No se identifican linfonodos mediastínicos aumentados de tamaño. No se observan lesiones óseas de aspecto agresivo. Cambios degenerativos de columna dorsal. Catéter venoso epicutáneo derecho con extremo distal en vena cava superior. Sonda de alimentación con extremo distal en estómago.

Impresión:
Focos de condensación en lóbulo inferior izquierdo y lóbulo superior derecho, compatibles con neumonía. Dilatación de aorta ascendente. Dilatación del tronco de la arteria pulmonar y de cavidades derechas, puede estar en contexto de hipertensión pulmonar. Ateromatosis aórtica y coronaria.